INFORME DE TC DE TÓRAX
HALLAZGOS: Árbol tráqueo bronquial principal permeable. Dilatación bronquial cilíndrica en el lóbulo medio. Pulmones adecuadamente insuflados. No se observan imágenes de condensación. Nódulo calcificado de 3 mm en el segmento basal posterior del LID (imagen 125). Opacidades apicales bilaterales de base pleural, de aspecto cicatricial. Superficies pleurales y pericardio sin alteraciones. Corazón de tamaño normal. Grandes vasos mediastínicos de trayecto y calibre normales. Pequeñas placas calcificadas parietales, en arco aórtico. Origen común de la arteria carótida común izquierda y del tronco braquiocefálico derecho, como variante anatómica. Se observa un engrosamiento parietal circunferencial del tercio distal del esófago hasta la unión gastroesofágica, con leve dilatación hacia proximal y asociado a la presencia de pequeños linfonodos circundantes de hasta 9 mm. La lesión descrita aparentemente respeta un plano graso con la aorta. Adenopatías hiliares bilaterales de hasta 14 mm., con pequeñas calcificaciones. Esqueleto torácico sin lesiones visibles.
IMPRESIÓN: Engrosamiento y estenosis parietal del esófago distal y compromiso de la unión esófago gástrica. Adenopatías hiliares y periesofágicas. Bronquiectasias aisladas en el lóbulo medio.